HALLAZGOS:
Tráquea y bronquios permeables. Pulmones sin imágenes de condensación. La pequeña opacidad nodular en vidrio esmerilado del LID, persiste de similares características, mide 7 mm (imagen 229). No han aparecido otros nódulos. Superficies pleurales y pericardio sin alteraciones. Corazón de tamaño normal. Grandes vasos mediastínicos de trayecto y calibre normales. Dilatación de arterias bronquiales desde la aorta descendente proximal y el arco aórtico hasta 4 mm. No se observa linfonodos mediastínicos aumentados de tamaño. Esqueleto torácico sin lesiones traumáticas ni infiltrativas. Foco de enostosis en el 7mo arco costal derecho y en cabeza humeral izquierda. Nódulo cutáneo dorsal derecho sin cambios en los controles. Tejido tímico en el mediastino anterior, posiblemente por hiperplasia.

IMPRESIÓN:
Pequeño nódulo del lóbulo inferior derecho, estable. Dilatación de arterias bronquiales.